Informe de TC de tórax
Descripción de hallazgos: Válvula aórtica tricúspide. La raíz aórtica de los siguientes diámetros: Anillo 23 Senos 25 Unión seno tubular 20. Aorta ascendente tubular de 28 mm. No hay calcificación significativa de la aorta ascendente. Arco aórtico de calibre normal, presentando origen conjunto de la arteria braquiocefálica y carótida izquierda. Troncos supraaórticos permeables con leve ateroma parcialmente calcificado. Se tiene buena representación de ambas mamaria interna, que presentan buen calibre y flujo conservado. Arterias coronarias de origen convencional, con calcificación severa. Ateromatosis parcialmente calcificada del arco y segmento descendente, sin placas ulceradas ni estenosis significativa. Arteria pulmonar dilatada alcanzando 34 mm. VI con hipertrofia concéntrica severa. Tráquea y bronquios principales de calibre normal, permeables. Opacidades centrolobulillares agrupadas en lóbulo inferior derecho de aspecto de foco de bronquiolitis. Cavidades pleurales libres. Vena cava superior sin alteraciones. Catéter de hemodiálisis yugular derecho con extremo distal en aurícula ipsilateral. leve derrame pericárdico. No se identifican adenopatías mediastínicas ni axilares. Glándula tiroides y esófago sin lesiones. No se identifican lesiones óseas de carácter destructivo. Colelitiasis. Nefropatía crónica bilateral. En imagen de abdomen superior se observa estenosis severas ateromatosas en el origen de ambas arterias renales.
Impresión diagnóstica: Ateromatosis aórtica y coronaria. Signos de hipertensión pulmonar. Hipertrofia concéntrica severa del VI. Estenosis severa ostial de arterias renales.